TC de tórax

Hallazgos:
Vía aérea principal permeable. Bronquios de lóbulos inferiores levemente aumentados de calibre y con paredes engrosadas compatibles con bronquiectasias cilíndricas, se observa tenue patrón mosaico. No se observan imágenes sugerentes de condensación en el parénquima pulmonar. Algunas tenues opacidades reticulares inter e intralobulillares predominantemente periféricas y hacia las bases, sin panalización. Se observan pequeños nódulos centrolobulillares difusos. Enfisema pulmonar paraseptal leve con bula de 35 mm en la língula. Nódulo pulmonar sólido de 5 mm en lóbulo medio (img 153). No se observa derrame pleural. No se observa linfonodos mediastínicos aumentados de tamaño. Corazón aumentado de tamaño. Cable marcapaso en VD. No se observa derrame pericárdico. Aorta y vasos supraaorticos de trayecto y calibre normal. Ateromatosis parcialmente calcificada aórtica Arteria pulmonar aumentada de calibre, mide 32 mm de diámetro. No se observa dilatación de arterias bronquiales. Gruesas calcificaciones en tejido mamario derecho. Tiroides realza en forma heterogénea, se observa pequeña calcificación de 2 mm en lóbulo izquierdo.

Impresión:
Nodulo pulmonar indeterminado. Discretas bronquiectasias y leve fibrosis cortical en lóbulos inferiores, de patrón no específico. Aumento de calibre de arteria pulmonar sugerente de hipertensión pulmonar. Cardiomegalia. Ateromatosis aórtica.